Tomografía computada de tórax

Hallazgos:
Ha disminuido el patrón en vidrio esmerilado y se ha reemplazado por un patrón preferentemente reticular fino en ambos pulmones. Han disminuido también los nódulos pulmonares visibles en estudio anterior, por ejemplo uno de ellos ubicado en el segmento basal posterior que medía 12 mm actualmente mide 8,5 mm. Otro nódulo ubicado en el segmento superior que medía 10 mm, actualmente mide 8 mm. Otro nódulo de 12 mm del segmento basal lateral posterior izquierdo actualmente mide 7 mm. No se observa derrame pleural. Grandes vasos y corazón sin cambios. Linfonodos mediastínicos de tamaño normal.